INFORME DE TC DE TÓRAX
HALLAZGOS: Examen con artefacto de movimiento. Árbol traqueo bronquial principal permeable. No se observan imágenes de condensación. Pequeños nódulos pulmonares bilaterales menores a 3 mm, sin cambios (imágenes derechas: 85, 214, 245 y a izquierda: 155). Superficie pleural y pericardio sin alteraciones. Corazón aumentado de tamaño a expensas de ambas aurículas. Aorta y arteria pulmonar de trayecto y calibre conservados. Calcificaciones parietales aórticas y de arterias coronarias. Linfonodo hilio derecho prominente, sin variaciones. El esqueleto torácico no presenta lesiones traumáticas ni infiltrativas evidentes.
IMPRESIÓN DIAGNÓSTICA: Pequeños nódulos pulmonares menores a 3 mm, de aspecto inespecífico, sin cambios. Ateromatosis de la aorta y arterias coronarias. Dilatación biauricular.